TC de tórax

Hallazgos:
Traquea y bronquios permeables, de calibre conservado. No se observan nódulos pulmonares. Moderado derrame pleural izquierdo que ha disminuido al comparar con estudio previo de marzo. Atelectasia en el lóbulo inferior izquierdo y segmento lingular inferior. Grandes vasos de trayecto y calibre conservado. Vía venosa con extremo en vena cava superior. Corazón de tamaño normal. Pericardio sin alteraciones. Las adenopatías mediastínicas, axilares y de la cadena mamaria izquierda. Nódulo tiroideo izquierdo sin cambios.

Impresión diagnóstica:
Moderado derrame pleural izquierdo que ha disminuido al comparar con estudio anterior. Disminución significativa de tamaño de las adenopatías mediastínicas, axilares y de la cadena mamaria izquierda.